DESCRIPCIÓN DE HALLAZGOS:
Arbol traqueo-bronquial principal permeable identificándose imagen endoluminal en a la pared ántero-lateral derecho de la tráquea la que presenta algunas calcificaciones en su interior, sin cambios respecto a estudios previos. Bronquiectasia del segmento apical del lóbulo superior derecho sin cambios. Numerosos nódulos pulmonares sólidos, bilaterales que miden entre 3 y 10 mm de diámetro mayor, que se ha mantenido estable respecto a estudio previo. Las opacidades en vidrio esmerilado en relación al segmento apical posterior izquierdo descritas en estudio previo no se identifican en el presente estudio. Pequeño quiste enfisematoso aislado de hasta 5 mm en el lóbulo superior derecho, sin cambios. No se identifican imágenes de condensación. No se observa derrame pleural. Pericardio sin alteraciones. Corazón de tamaño normal. Grandes vasos mediastínicos de trayecto y calibre normales. El tronco de la arteria pulmonar mide hasta 25 mm. Calcificaciones parietales aórticas. Adenopatías mediastínicas de hasta 11 mm de diámetro, de similar tamaño respecto a estudio previo. No se identifican lesiones óseas de aspecto agresivo.

IMPRESIÓN:
Nódulos pulmonares bilaterales de carácter indeterminado, sin variaciones respecto a estudio previo. Adenopatías mediastínicas estables. Ateromatosis aórtica.